Tomografía computada de tórax
Hallazgos: Vía aérea principal permeable. Enfisema paraseptal sustancial y trazas de enfisema centroacinar. Opacidades en vidrio esmerilado peribroncovasculares, parcheadas confluentes en el lóbulo medio y, en menor medida, en los segmentos anterior del LSD y basal anterior del LID. Nódulos sólidos de 4 mm en segmentos anterior del LSI (imagen 128), superior (imagen 188) y anteromedial del LII (imagen 250). Nódulos subsólidos de 3 y 4 mm en língula (imágenes 230 y 256, respectivamente). Superficies pleurales y pericardio sin alteraciones. Corazón de tamaño normal. Grandes vasos mediastínicos de calibre normal, permeables. El tronco de la arteria pulmonar mide 28 mm. Adenopatía periesofágica superior de 7 mm. No se observa lesiones óseas destructivas. Esófago calibre normal, con leve hipercaptación del contraste del borde luminal de la pared.
Impresión diagnóstica: Ocupación del espacio aéreo en el campo pulmonar derecho, predominantemente en el LM, según lo descrito, de aspecto inflamatorio-infeccioso. Leve enfisema pulmonar. Signos sugerentes de esofagitis. Pequeña adenopatía periesofágica.